TC DE TÓRAX
Hallazgos. Tráquea y bronquios principales permeables de calibre normal. Opacidades en vidrio esmerilado multifocales bilaterales con compromiso difuso de ambos campos pulmonares algunos de morfología ovalada con compromiso de la periferia pulmonar asociado a pequeñas bronquielecctasias en algunas de las opacidades en vidrio esmerilado y leve compromiso reticular periferico. Corazón de tamaño normal. No hay derrame pleural ni pericárdico. Aorta torácica de calibre normal con leve ateromatosis.
IMPRESIÓN: Neumonía multifocal bilateral altamente sugerente de COVID 19 - patrón típico.